TC DE TÓRAX
DESCRIPCIÓN DE HALLAZGOS: Árbol traqueo-bronquial principal permeable. Opacidades de relleno alveolar apical sugerente de cambios post actínicos. Masa pulmonar mal definida en el lóbulo superior izquierdo, central, que contacta el mediastino y la aorta, sin un plano de clivaje, infiltra el hilio izquierdo, que rechaza la rama para el segmento anterior e infiltra la rama para el segmento apicoposterior, determina atelectasia parcial del segmento anterior y desplazamiento del mediastino a derecha y mide 58 x 76 mm. Masa pulmonar espiculada en el segmento posterior del lóbulo inferior izquierdo de 40 x 25 mm asociado a engrosamiento septal axial y periférico en el lóbulo inferior izquierdo. Dos nódulos de 5 y 4 mm en el lóbulo superior izquierdo. Moderado enfisema pulmonar de predominio centrolobulillar. Bandas atelectásicas bilaterales. Derrame pleural leve bilateral, mayor a izquierda. Corazón de tamaño normal. Leve derrame pericárdico. Ateromatosis aórtica y de arterias coronarias. Grandes vasos mediastínicos de trayecto y calibre normales. Adenopatía hiliar derecha de 12 mm (imagen 45). Esqueleto torácico sin lesiones traumáticas ni infiltrativas evidentes. Cambios post quirúrgicos en mama derecha.
IMPRESIÓN: Masas pulmonares izquierdas de aspecto neoplásico según lo descrito. Compromiso intersticial en el lóbulo inferior izquierdo sugerente de linfangitis carcinomatosa. Moderado enfisema pulmonar de predominio centrolobulillar. Adenopatías hiliares bilaterales. Derrame pleural leve bilateral, mayor a izquierda. Leve derrame pericárdico. Nódulos pulmonares izquierdos de naturaleza indeterminada. Ateromatosis aórtica y de arterias coronarias.